TC de tórax

Descripción de hallazgos:
Vía aérea principal permeable. Pulmones adecuadamente insuflados, sin focos de condensación. Pequeñas opacidades centrolobulillares en el segmentos lateral del lóbulo medio y basal lateral del lóbulo inferior derecho. No identifico nódulos sospechosos. No se identifica derrame pleural ni neumotórax. Corazón de tamaño normal, sin derrame pericárdico. Calcificaciones en el plano valvular aórtico. Grandes vasos mediastínicos de trayecto y calibre normales. Calcificaciones parietales de la aorta, vasos supraaórticos y arterias coronarias. No se observan adenopatías mediastínicas. Esqueleto torácico sin lesiones de aspecto agresivo. Nódulo tiroideo derecho de 14 mm. Hernia hiatal.

Impresión:
Opacidades centrolobulillares escasas en lóbulo medio e inferior derecho de aspecto inflamatorio-infeccioso patron atipico baja probabilidad COVID 19. Ateromatosis aórtica, de vasos supraaórticos y coronarias. Nódulo tiroideo derecho que se sugiere estudiar de forma dirigida con ecografía y diferida. Hernia hiatal.